TC de tórax

Hallazgos:
Aorta torácica de calibre y trayecto normales, permeable. Ateromatosis cálcica aórtica y de vasos supraaórticos. Normal nacimiento de troncos supraaórticos. Tronco de la arteria pulmonar de calibre normal, hasta 24 mm. Dilatación y defecto de llene hipodenso en ramas segmentarias basal posterior y basal lateral de la arteria pulmonar del lóbulo inferior derecho, compatible con trombo. Disminución de calibre de la vena cava superior, asociado a defectos de llene periféricos y centrales lineales compatibles con trombo, que se extienden hasta la aurícula derecha. Vena subclavia derecha con flujo filiforme en su tercio medio. Vena subclavia izquierda disminuida de calibre, con defecto central en su tercio lateral y flujo filiforme en sus tercios medio y medial. Venas innominada y yugular interna derecha con flujo filiforme. Vena yugular interna izquierda permeable. Desarrollo de numerosas venas colaterales venosas de la pared torácica, que predominan en tejido subcutáneo izquierdo. Vía aérea central permeable. Imagen de relleno alveolar heterogéneo, con áreas de "empedrado" y con borde convexo hacia el hilio de los segmentos basales del lóbulo inferior derecho. Atelectasia parcial en el aspecto posterior del lóbulo inferior izquierdo. Derrame pleural izquierdo laminar. Corazón de tamaño normal. No se observa derrame pericárdico. Calcificaciones coronarias y valvular aórtica. No se observan linfonodos mediastinicos aumentados de tamaño. Esqueleto torácico sin lesiones traumáticas ni infiltrativas. Incidentalmente se observa leve neumoperitoneo, líquido laminar perihepático y periesplénico, aumento de la densidad del tejido adiposo del hemiabdomen derecho y múltiples quistes renales bilaterales de hasta 5 mm.

Impresión diagnóstica:
Tromboembolismo pulmonar segmentario del lóbulo inferior derecho, sin signos de sobrecarga ventricular derecha, asociado a infarto - hemorragia alveolar de dicho lóbulo. Leve derrame pleural izquierdo. Signos de trombosis venosa crónica de vena cava superior, subclavia bilateral, yugular derecha e innominada, con desarrollo de numerosas venas colaterales en pared torácica. Mínima ascitis y mínimo neumoperitoneo. Resto sin cambios significativos.